Informe de TC de tórax
Hallazgos: Árbol tráqueo-bronquial principal permeable. Grandes vasos mediastínicos de trayecto y calibre normal. Numerosos nódulos pulmonares en vidrio esmerilado bilaterales, sin lesión dominante, el mayor de aproximadamente 6 mm en el segmento basal anterior del lóbulo inferior derecho (imagen 122) No se observa derrame pleural. No se observa linfonodos mediastínicos aumentados de tamaño. Corazón de tamaño normal.
Impresión diagnóstica: Nódulos pulmonares en vidrio esmerilado. Los menores de 5 mm pueden corresponder a manifestación de bronquiolitis respiratoria asociada a tabaquismo. Los mayores de 5 mm se sugiere controlar en plazo de tres meses para evaluar persistencia. La probabilidad de que nodulos en vidrio esmerilado correspondan a implantes secundarios es baja.